Descripción de hallazgos: Árbol tráqueo-bronquial principal permeable. No se observan imágenes de condensación ni nódulos sospechosos. nódulos calcificados de 5 y 4 mm en el segmento anterior del lóbulo superior izquierdo, benignos (imágenes 106 y 117 respectivamente). Reticulado subpleural bibasal, algo mayor a derecha, con escasas bronquiolectasias por tracción. Superficies pleurales y pericardio sin alteraciones. No se observa derrame pleural ni neumotórax. Corazón aumentada tamaño, a expensas de la aurícula derecha, con algunas burbujas de aire en su interior, al igual que la vena subclavia derecha. Tronco de la arteria pulmonar aumentado de calibre, mide 40 mm de diámetro a nivel de la bifurcación, con una relación arteria pulmonar / aorta mayor a 1. Placas ateromatosas calcificadas en arteria coronaria izquierda, arco aórtico y aorta descendente. Tronco común para el origen de arteria nominada y de la arteria carótida común izquierda. El resto de los grandes vasos mediastínicos presentan normal trayecto y calibre. No se observa linfonodos mediastínicos ni hiliares aumentados de tamaño.
Impresión: Signos de enfermedad intersticial difusa con patrón indeterminado para UIP. Aumento de calibre de la arteria pulmonar, que puede estar en contexto de hipertensión pulmonar. Ateromatosis cálcica aórtica y coronaria.